Informe de TC de tórax

Hallazgos:
Examen técnicamente adecuado, con buena opacificación de la arteria pulmonar y sus ramas. No se observan defectos de llene en el árbol arterial pulmonar compatibles con trombos. Tronco de la arteria pulmonar de 20 mm de diámetro. Cámaras cardiacas de tamaño conservado, con relación VD/VI < 1. Leve derrame pericardico. Grandes vasos mediastínicos sin alteraciones. Masa hiliar izquierda de 72 mm asociado a marcado engrosamiento nodular pleural izquierdo de aspecto neoplásico,, incluyendo pleural mediastínica, la cuál comprime los bronquios para los segmentos basales y lingular, y contacta ampliamente los grandes vasos, en particular las venas pulmonares estenosando la vena pulmonar superior izquierda, la pleural mediastínica, adyacente al corazón y nódulos pulmonares izquierdos de hasta 18 mm. Disminución de volumen del pulmón izquierdo, secundario a atelectasia. Nódulo sólido de 4 mm en el segmento basal posterior del LID. Aumento de tamaño de linfonodos en prevasculares y paratraqueles derechos, los mayores de 20 mm prevasculares. Nódulo de 14 mm en mediastino anterior izquierdo. No se observa derrame pleural. Árbol traqueo-bronquial principal permeable. Esqueleto torácico sin lesiones traumáticas ni infiltrativas evidentes.

Impresión:
Examen sin evidencias de tromboembolismo pulmonar. Masa hiliar izquierda asociada a engrosamiento nodular pleural izquierdo de aspecto neoplásico, nódulos pulmonares izquierdos, nódulo mediastínico anterior y adenopatías mediastínicas, posiblemente secundarias. Nódulo sólido en el segmento basal posterior del LID de naturaleza indeterminada.